Tomografía computada de tórax

Hallazgos:
Vía aérea principal permeable. Engrosamiento difuso de las paredes bronquiales. Impactaciones mucosas de la vía aérea distal. Disminución significativa de las opacidades en vidrio esmerilado centrolobulillares y de los pequeños focos de relleno alveolar bilaterales. No han aparecido nuevos focos de relleno alveolar. No se observa nódulos de carácter sospechoso. Quiste aéreo de pared fina basal izquierdo, sin cambios. No se observa derrame pleural. Grandes vasos mediastínicos de calibre conservado. Calcificaciones parietales aórticas. Corazón de tamaño normal. No se observa derrame pericárdico. Calcificaciones coronarias. Muy pequeña hernia hiatal por deslizamiento. No se observa adenopatías. Pequeños nódulos hipodensos tiroideos bilaterales. Esqueleto torácico sin lesiones destructivas. Signos de daño hepático crónico.

Impresión:
Disminución significativa del compromiso inflamatorio de vía aérea pequeña bilateral. Ateromatosis aortocoronaria. Pequeña hernia hiatal.